TC de tórax

Hallazgos:
Vía aérea principal permeable. No se observa condensaciones ni nódulos pulmonares. Superficie pleural lisa, sin derrame. Grandes vasos mediastínicos permeables y de calibre normal. Reservorio de quimioterapia pectoral derecho, con extremo de catéter en la unión cavo atrial. Corazón de tamaño normal, no se observa derrame pericárdico. Linfonodos mediastínicos normales. No se observa lesiones óseas infiltrativas.

Impresión:
Sin evidencia de diseminación secundaria, ni cambios significativos respecto examen previo.